Informe de TC de tórax

Descripción de hallazgos:
Árbol tráqueo-bronquial principal de calibre conservado. Enfisema centrolobulillar y paraseptal que predomina en lóbulos superiores. Engrosamiento de la pared bronquial y contenido mucoso en el lumen del bronquio para el segmento basal posterior del LII. Atelectasia subsegmentaria bibasales. Nódulos calcificados de 3 mm en el segmento lateral del lóbulo medio y del segmento superior del LII. Derrame pleural laminar a derecha. Linfonodos aumentados de tamaño localizados en los grupos prevascular, paratraqueal superior y paracardiaco derecho, que miden 14, 11 y 7 mm respectivamente. Grandes vasos mediastínicos de trayecto y calibre normal. Placas de ateroma de la pared aórtica y de los troncos arteriales supraaórticos, algunas calcificadas. Corazón de tamaño normal, sin derrame pericárdico. Nódulo tiroideo derecho hipondenso de 9 mm con calcificación central Signos de daño hepático cronico. Lesiones focales hepáticas de 46 mm y 44 mm con escaso realce en fase arterial.

Impresión:
Adenopatías mediastínicas del grupo prevascular, paratraqueal superior y paracardíaco derecho. Enfisema leve. Derrame pleural laminar a derecha. Ateromatosis de la aorta y de los troncos arteriales supraaórticos. Signos de daño hepatico crónico con lesiones focales solidas.